TC de tórax

Hallazgos:
Examen técnicamente adecuado, con buena opacificación de la arteria pulmonar y sus ramas. No se observan defectos de llene en el árbol arterial pulmonar compatibles con trombos. Tronco de la arteria pulmonar de 29 mm de diámetro. Cámaras cardiacas de tamaño conservado, con relación VD/VI < 1. Ateromatosis calcificada aórtica y supra aórtica. No se observan linfonodos mediastínicos aumentados de tamaño. No se observa derrame pleural. Pericardio sin alteraciones. Árbol traqueo-bronquial principal permeable, con discreto engrosamiento de sus paredes en forma difusa. No se observa imágenes de condensación ni nódulos pulmonares sospechosos. Finas bandas atelectásicas bibasales. Cambio degenerativos de la columna dorsal.

Impresión:
Examen sin evidencias de tromboembolismo pulmonar. Ateromatosis calcificada aórtica y supra aórtica. Discreto engrosamiento de las paredes bronquiales en forma difusa. Finas bandas atelectásicas bibasales.